Descripción de hallazgos: Árbol tráqueo-bronquial principal permeable. Grandes vasos mediastínicos de trayecto y calibre normal. Pulmones bien insuflados, sin imágenes de condensación. Paredes bronquiales engrosadas en bases, con impactación mucosa y opacidades nodulares en vidrio esmerilado de menos de 3mm, agrupadas, en segmento basal anterior derecho, de aspecto inflamatorio. No se observa derrame pleural ni neumotórax. No se observa linfonodos mediastínicos aumentados de tamaño. Corazón de tamaño normal. Placas ateromatosas aorticas.
Impresión diagnóstica: Examen sin evidencia de diseminación tumoral.